Hallazgos: Árbol traqueo-bronquial principal permeable. Distorsión de la arquitectura pulmonar y disminución de volumen. Densidades reticulares, engrosamiento de los septos y vidrio esmerilado bilateral, asociado a numerosas bronquiectasias por tracción y abundante panalización de predominio basal. Estos elementos de fibrosis, determinados por bronquiectasias y panal, si bien hacia la base muestran cierto compromiso peribroncovascular, presentan mayor extensión y predominio subpleural. Extenso patrón micronodular bilateral, muestra abundantes nódulos que presentan distribución perilinfática, con algunos de ellos calcificados. También se aprecian algunos nódulos de morfología irregular que pudieran corresponder a confluencia de micronódulos. Masas coalescentes de partes blandas parcialmente calcificadas, de morfología irregular y contornos mal definidos, localizadas en ambos lóbulos superiores y en segmento superior del LID, que determinan retracción y distorsión de la arquitecura pulmonar. No visualizo imágenes de cavitación Múltiples adenopatías mediastínicas e hiliares bilaterales de hasta 18mm, la mayoría calcificadas, con algunas de ellas que muestran patrón de calcificación tipo “cáscara de huevo”. Adenopatías retrocrurales y cervicales bajas y algunos linfonodos axilares prominentes. Corazón de aumentado de tamaño, con marcada dilatación de cavidades derechas. Calcificación en vasos coronarios. Moderado derrame pericárdico. Dilatación del tronco de la arteria pulmonar, mide hasta 39mm. No se observa derrame pleural. Esqueleto torácico sin lesiones de aspecto agresivo.
Impresión: Pneumoconiosis complicada (silicosis con fibrosis masiva progresiva) asociado a compromiso intersticial difuso con patrón compatible con UIP. Cardiomegalia, con severo crecimiento de cavidades derechas. Dilatación del tronco de la arteria pulmonar, como signos de hipertensión pulmonar Moderado derrame pericárdico. Ateromatosis coronaria